Tomografía computada de tórax

Hallazgos:
Árbol traqueo-bronquial principal permeable. Parénquima pulmonar sin imágenes de condensación ni nódulos mayores de 4 mm. Pequeños nódulos calcificados de hasta 4 mm en los segmento superior del LID, apicoposterior del LII, benignos. Corazón de tamaño normal. Calcficaciones valvulares aorticas. No se observa derrame pericárdico. Grandes vasos mediastínicos de trayecto y calibre normales. Placas calcificadas parietales aorticas y de sus ramas coronarias. Persisten adenopatías cervicales bajas, supraclaviculares, paratraqueales superiores e inferiores bilaterales, subaórticos, subcarinales, paraaórticos, hiliares, axilares bilaterales, las que han disminuido significativamente de tamaño. En particular, han disminuido los conglomerados adenopaticos subcarinales, que actualmente miden 40 x 27 mm (medían 60 x 48 mm). No se observa derrame pleural. Esqueleto torácico sin lesiones óseas destructivas. Cambios degenerativos multisegmentarios de la columna dorsal.

Impresión diagnóstica:
Control de leucemia linfática crónica con disminución de tamaño de las adenopatías multicompartimentales conocidas. Ateromatosis aortocoronaria.